TC de tórax
Hallazgos: Aorta de calibre y trayecto normales, con placas de ateroma parcialmente calcificadas a nivel del arco y porción descendente, que no determinan estenosis significativas. No se identifican signos de disección, aneurisma ni trombosis. Tronco de la arteria pulmonar de 25 mm de diámetro. Corazón de tamaño normal. Linfonodos mediastínicos de tamaño normal. Superficies pleurales y pericardio sin alteraciones. Árbol traqueo-bronquial principal permeable. Pulmones adecuadamente insuflados, sin imágenes de condensación ni nódulos. Esqueleto torácico sin lesiones.
Impresión diagnóstica: Ateromatosis aórtica.